INFORME DE TC DE TÓRAX
DESCRIPCIÓN DE HALLAZGOS: Árbol traqueo-bronquial principal permeable. No se observa imágenes de condensación. Algunos nódulos centrolobulillares en el segmento anterior del lóbulo superior izquierdo. Pequeño nódulo de 4 mm en el segmento lateral del lóbulo medio. Superficies pleurales y pericardio sin alteraciones. Corazón de tamaño normal. Grandes vasos mediastínicos de trayecto y calibre normales. Se observan algunas adenopatías mediastínicas paraaórticas, subaórticas, subcarinales, hiliares izquierdas y las de mayor tamaño paratraqueales inferiores derechas que miden hasta 11 mm. También a adenopatías axilares derechas de hasta 14 mm. Esqueleto torácico sin lesiones agresivas.
IMPRESIÓN: Nódulos centrolobulillares en el lóbulo superior izquierda, sugerentes de una bronquiolitis infecciosa. Considerar micobacterias. Adenopatías mediastínicas, hiliares izquierdas y axilares derechas.